TC de tórax

Hallazgos:
Árbol traqueo-bronquial principal permeable. Pulmones sin imágenes de condensación. Enfisema centrolobulillar aislado. Atelectasias en banda basales izquierdas. Nódulo en el lóbulo medio (imagen 96), que mide 9 mm. Otros pequeños nódulos menores de 4 mm bilaterales. Nódulo en vidrio esmerilado (imagen 61) que mide 6 mm, asociado a opacidades en vidrio esmerilado en segmento posterior del LSD. También se observa tenue vidrio esmerilado en el lóbulo inferior derecho. Superficies pleurales y pericardio sin alteraciones. Corazón de tamaño normal. Grandes vasos mediastínicos de trayecto y calibre normales. Ateromatosis coronaria. No se observa linfonodos mediastínicos aumentados de tamaño. Esqueleto torácico sin lesiones traumáticas ni infiltrativas evidentes.

Impresión diagnóstica:
Nódulo pulmonar derecho que puede corresponder a implante secundario. Nódulo y opacidades en vidrio esmerilado pulmonares derechas, inespecíficas. Leve enfisema pulmonar.